INFORME DE TC DE TÓRAX

HALLAZGOS:
Vía aérea central y bronquios principales permeables. Nódulos centrolobulillares difusos y patrón en árbol en brote periférico, asociado a bronquiectasias cilíndricas en ambos lóbulos superiores. Condensación periférica en segmento anterior del lóbulo superior derecho. Lesión nodular periférica del segmento lateral del lóbulo medio de aproximadamente 3 cm, con area central hipodensa. Escasas áreas de engrosamiento septal en lóbulo medio y segmento basal anterior del LID. Nódulos pulmonares en el segmento posterior y apical del lóbulo superior derecho, al menos tres, que miden hasta 7mm. Engrosamiento pleural nodular en el receso costofrenico derecho. Banda atelectasica basal izquierda. Moderado derrame pleural en la base pulmonar derecha y en la cisura mayor derecha, biconvexo, que determina atelectasia parcial del lóbulo inferior derecho. Grandes vasos mediastinicos de trayecto y calibre conservado. Corazon de tamaño conservado. Leve derrame pericardico. Placas de ateroma calcificadas en aorta toracica, arterias coronarias y valvula mitral. Adenopatias paratraqueales inferiores de hasta 11mm.

IMPRESIÓN DIAGNÓSTICA:
Signos de bronquiolitis infecciosa en ambos lobulos superiores. Condensacion periferica lobulo superior derecho, opacidad nodular periferica con centro necrotico del lobulo medio. Moderado derrame pleural derecho de aspecto loculado. Atelectasia parcial del lobulo inferior derecho. Nodulos pulmonares en LSD de aspecto inespecifico. Se sugiere estudio con contraste endovenoso para mejor caracterización.